Informe de TC de tórax
Hallazgos: Árbol traqueo-bronquial principal permeable. Pulmones adecuadamente insuflados, sin imágenes de condensación ni nódulos. Superficies pleurales y pericardio sin alteraciones. Corazón de tamaño normal. Grandes vasos mediastínicos de trayecto y calibre normales. el tronco de la arteria pulmonar mide 19mm. No se observan linfonodos mediastínicos de tamaño mayor a 10 mm. timo de aspecto normal para la edad. Esqueleto torácico sin lesiones.
Impresión: Examen sin hallazgos patológicos.